Informe de TC de tórax
Hallazgos: Tráquea y bronquios principales bifurcación de calibre normal, permeables. Nódulo calcificado de 2 mm con caracteres de granuloma en lóbulo inferior derecho. No se identifican otras lesiones nodulares pulmonares ni áreas de condensación. No se observa derrame pleural. Corazón de tamaño normal. Arteria pulmonar de calibre conservado. Aorta de calibre y trayecto normales. Vena cava superior y troncos vasculares supraaórticos de calibres conservados. No se identifican adenopatías mediastínicas ni axilares. Pared torácica sin lesiones. No se identifican lesiones óseas de carácter destructivo.
Impresión diagnóstica: Control Ca testicular. Examen sin evidencias de compromiso metastásico por su enfermedad de base.